Informe de TC de tórax

Hallazgos:
Árbol traqueo-bronquial principal permeable. Algunos nódulos centrolobulillares en ambos ápices, sin cambios. Persiste opacidad nodular triangular de 3 mm en el segmento basal posterior del lóbulo inferior izquierdo (imagen 205). Pequeños nódulos (3) de 3 mm en el segmento apical de lóbulo superior derecho (imagen 90), anterior del LSD (imagen 91, serie 1) y en el segmento superior del LID (imagen168, serie 1), no evidentes en examen previo. Engrosamiento septal y leve retículo periférico en el segmento anterior del lóbulo superior derecho y en el segmento lateral del lóbulo medio, posiblemente post actínicos, sin cambios. Mínimo enfisema centrolobulillar. Superficies pleurales y pericardio sin alteraciones. Corazón de tamaño normal. Grandes vasos mediastínicos de trayecto y calibre normales. No se observa linfonodos mediastínicos ni axilares aumentados de tamaño. Esqueleto torácico sin lesiones traumáticas ni infiltrativas evidentes. Imagen esclerótica de 9 mm en el cuerpo vertebral de T11 y otra radiolúcida de 6 mm en el cuerpo de T7, sin cambios. Nódulos mamarios bilaterales, sin cambios. Clips metálicos en mama derecha.

Impresión diagnóstica:
Pequeños nódulos pulmonares derechos, algunos de reciente aparición. Cambios post actínicos pulmonares a derecha.